Tomografía computada de tórax

Hallazgos:
Examen técnicamente adecuado, con adecuada opacificación de arteria pulmonar y sus ramas. Se observan defectos de llene endoluminal, compatibles con trombos segmentarios, que comprometen la arteria interlobar izquierda y los segmentos basales anterior y lateral izquierdos. Defecto de llene periferico en arteria interlobar derecha. Tronco de la arteria pulmonar de 25 mm de diámetro. Relación VD/VI < 1. Ambos valores en rango normal. Grandes vasos mediastínicos sin alteraciones. Linfonodos mediastínicos de tamaño normal. Corazón de tamaño normal. Leve derrame pleural izquierdo. Árbol traqueo-bronquial principal permeable. Pulmones adecuadamente insuflados, con una opacidad de forma triangular y base pleural, que compromete el segmento basal lateral izquierdo. Esqueleto torácico sin lesiones.

Impresión:
Tromboembolismo pulmonar multisegmentario sin signos de hipertensión pulmonar ni sobrecarga de ventrículo derecho. Probable infarto pulmonar basal lateral izquierdo. Leve derrame pleural izquierdo.